Informe de TC de tórax

Hallazgos:
Se observan dos tubos de drenaje, uno en la región retrofaringea y otro orientado hacia mediastino inferior cuyo extremo distal se prolonga hasta la región subcarinal por detrás del bronquio fuente izquierdo. No se observa colecciones mediastínicas. Árbol traqueo bronquial principal permeable. Derrame pleural laminar bilateral con fenómenos de atelectasia pasiva en el parénquima pulmonar adyacente. Calcificaciones parietales aórticas. Cámaras cardíacas de tamaño dentro de rangos normales. Calcificaciones en arterias coronarias. Calcificaciones en el plano de la válvula aórtica y en el anillo de la válvula mitral.